TOMOGRAFÍA COMPUTADA DE TÓRAX
ANTECEDENTES CLINICOS: Tubo endotraqueal bien posicionado. Árbol tráqueo bronquial principal permeable. Sonda naso enteral en esófago con extremo distal acodado en esófago distal. Vía venosa subclavia con extremo distal insinuandose en auricula derecha. Tronco de arteria pulmonar de calibre normal (2.7 cm). Grandes vasos mediastínicos de calibre y trayecto conservado. No observo adenopatías mediastínicas mayores a 10 mm. Atelectasia de ambos lóbulo inferiores y del lóbulo medio, asociado a leve derrame pleural bilateral. Atelectasia subsegmentaria del segmento posterior del lobulo superior derecho. No se observa neumotórax. Corazón de tamaño normal. No se observa derrame pericárdico.
IMPRESIÓN: Atelectasia bibasal, asociado a leve derrame pleural bilateral.